Tomografía computada de tórax

Descripción de hallazgos:
Vía aérea principal permeable. Traqueostomía bien posicionada. Ha disminuido la condensación - atelectasia del lóbulo inferior derecho. Se ha resuelto la del lóbulo medio. Leve disminución de la atelectasia - condensación del lóbulo inferior izquierdo. Ha disminuido el compromiso micronodular pulmonar bilateral y las opacidades en vidrio esmerilado que predominaban en el pulmón derecho y el engrosamiento septal liso. Derrame pleural a derecha sin cambios significativos, persiste el engrosamiento difuso y realce de las hojas pleurales. El derrame pleural izquierdo loculado ha disminuido de tamaño en comparación a examen previo y ha aumentado el componente de gas en su espesor. El derrame pleural izquierdo se extiende al plano muscular de la pared torácica lateral izquierda. Persiste el engrosamiento y realce pleural. Tubo pleural izquierdo de punto de inserción más anterior

Impresión diagnóstica:
Se ha instalado otro tubo pleural izquierdo de punto de inserción más posterior, que impresiona tener un trayecto subpulmonar con extremo distal en la región paraaórtica izquierda, extrapleural, retrocrural izquierdo a 3 mm de la aorta descendente con un claro plano de clivaje. Liquido laminar y algunas burbujas de gas en la pared torácica posterolateral izquierda, drenaje multi propósito in situ. Adenopatías mediastínicas con centro necrótico, sin cambios. Se ha instalado una nueva sonda enteral con su extremo distal en duodeno. Resto sin cambios significativos.